Descripción de hallazgos: Vía aérea principal permeable. Múltiples nódulos y masas pulmonares bilaterales de densidad homogénea distribuidas en todos los lóbulos, con evidencia también de lesiones en los segmentos basales izquierdos, no visibles por derrame y atelectasia en estudio previo. Atelectasias bibasales, con compromiso de gran parte del lóbulo inferior derecho. Aumento del derrame pleural derecho, asociado a desplazamiento del catéter pigtail derecho hacia la pared torácica lateral. Derrame pleural izquierdo de significativa menor cuantía con tubo de drenaje pigtail bien posicionado en la región basal del espacio pleural. Corazón de tamaño normal. Pericardio sin alteraciones. Ateromatosis coronaria. Grandes vasos hiliares y mediastínicos de trayecto y calibre conservado. Placas de ateroma calcificadas en vasos supra-aórticos, arco aórtico y aorta descendente. Catéter venoso subclavio derecho con extremo distal en aurícula derecha. Múltiples linfonodos mediastínicos aumentados de tamaño, sin cambios respecto a examen previo. Lesiones degenerativas en cuerpos vertebrales.
Impresión diagnóstica: Aumento del derrame pleural derecho asociado a desplazamiento del catéter pigtail hasta la pared torácica. Disminución del derrame pleural izquierdo con catéter pigtail bien situado. Resto del estudio sin cambios significativos.